Informe de TC de tórax
Hallazgos: Traquea y vía aérea central permeable, de calibre normal. Compromiso pulmonar difuso caracterizado por enfisema en los lóbulos superiores y panalización cortical en la periferia del lóbulo medio, língula y en mayor medida ambos lóbulos inferiores, con discreta progresión respecto a estudio de 2014. Nódulos sólidos descritos en segmento apicoposterior del LSI, y superior del LII (de 5 y 2mm respectivamente) sin cambios significativos. En el lóbulo inferior izquierdo ha aparecido una opacidad focal de contorno relativamente bien definido e irregular de aproximadamente 24 mm en el eje mayor. Corazón de tamaño normal, pericardio levemente engrosado, sin cambios. Aorta calcificada. No observo derrame pleural ni neumotórax. Ganglios mediastínicos sin cambios.
Impresión: Enfermedad pulmonar difusa con patrón de enfisema y signos de fibrosis, con discreta progresión respecto a estudio previo. Nodulos pulmonares sin cambios. Aparición de opacidad focal en LII cuyo diagnóstico diferencial incluye un foco neumónico versus lesión neoplásica. Ateromatosis aórtica.